Informe de TC de tórax

Hallazgos:
Tráquea y bronquios fuentes permeables, de calibre conservado. Secreciones en el lumen del bronquio fuente izquierdo. Engrosamiento difuso de las paredes bronquiales. Extensas bronquiectasias quísticas distribuidas en el segmento anterior y posterior del lóbulo superior derecho, lóbulo medio y en lóbulos inferiores, asociadas a impactación mucosa y a pequeños niveles líquidos en la bronquiectasia de mayor tamaño. Algunos nódulos centrolobulillares periféricos bilaterales. Enfisema paraseptal y centroacinar leve. Nódulo sólido en el segmento basal posterior del lóbulo inferior izquierdo que mide 7 mm. (250) Atelectasia del segmento medial del lóbulo medio. Adenopatía hiliar derecha de 11 mm. No se observan otros linfonodos mediastínicos mayores a 10 mm. Corazón de tamaño normal. Ateromatosis calcificada en vasos coronarios y aorta. Aorta de calibre y trayecto conservados. Tronco de la arteria pulmonar de calibre normal, mide 25 mm. No se observa derrame pericárdico ni pleural. Esqueleto torácico sin lesiones destructivas. Espondilosis de columna vertebral. Secuelas de fracturas costales anteriores izquierdas. Nódulo hipodenso exofítico renal derecho aspecto quístico de 24 mm.

Impresión:
Bronquiectasias quísticas bilaterales y algunos signos inflamatorios de la vía aérea. Nódulo en lóbulo inferior izquierdo, indeterminado. Adenopatía hiliar derecha. Enfisema pulmonar moderado. Ateromatosis aortocoronaria.